Tomografía computada de tórax
Hallazgos: Resección parcial del lóbulo inferior derecho. No se identifican nódulos pulmonares. Neumotórax en el plano de la cisura a derecha. Derrame pleural derecho en el seno costofrenico anterior y paracardiaco anterior No se observa linfonodos mediastínicos aumentados de tamaño. Cámaras cardíacas de tamaño normal.